Descripción de hallazgos: Árbol traqueo-bronquial principal permeable. No identifico condensaciones ni nódulos sospechosos. Trazas de enfisema centroacinar apical. Superficies pericárdicas y pleurales sin alteraciones. Corazón de tamaño normal. Grandes vasos mediastínicos de trayecto y calibre normales. No se observa linfonodos mediastínicos aumentados de tamaño. Esqueleto torácico sin lesiones agresivas. Lesión focal hipodensa de bordes escleróticos en el cuerpo de T6, que no presenta un comportamiento tomográfico agresivo. Espondilosis dorsal.
Impresión: Mínimo enfisema pulmonar.